Tomografía computada de tórax

Hallazgos:
Examen limitado por arterfactos de movimiento. Se obtiene adecuado contraste de la arteria pulmonar y sus ramas, no identificándose defectos de llene sugerentes de tromboembolismo. El tronco pulmonar mide 30 mm, previo a su bifurcación. Aumento del tamaño del corazón en forma global. Aorta de trayecto y calibre dentro de límites normales, presenta placas de ateroma calcificados al igual que la arteria esplénica. Árbol tráqueo-bronquial principal permeable. Parénquima pulmonar sin sombras de condensación ni nódulos. Fenómenos hipoventilatorios en base pulmonar izquierda. No se observa derrame pleural ni neumotórax. No se observa linfonodos mediastínicos aumentados de tamaño.

Impresión:
Examen sin evidencias de tromboembolismo pulmonar. Cardiomegalia. Ateromatosis calcica de aorta intratoracica y de arteria espenica.